TOMOGRAFÍA COMPUTADA DE TÓRAX
HALLAZGOS: Se obtiene adecuado contraste de la arteria pulmonar, que mide 27 mm previo a su bifurcación y de sus ramas. Se observa un dudoso defecto de rellene a nivel del origen del segmento apical del lóbulo superior derecho, que podría corresponder a un pequeño TEP, no obstructivo. Corazón de adecuado tamaño. Adenopatía del hilio derecho, sin cambios significativos con respecto a examen previo del 26.05.2010, mide 18 mm. Árbol traqueo bronquial, sin alteraciones. Nódulo pulmonar de 7 mm en el segmento anterior del lóbulo superior a nivel paracisural sin cambios significativos, mide 7 mm. Masa de los segmentos basales posteriores derecho de similares características con respecto a examen previo, mide 29 mm. Enfisema centrolobulillar de predominio apical bilateral. Ha aumentado el patrón reticular y la opacidad en vidrio esmerilado de predominio periférico y basal derecho. No se observa derrame pleural ni signos de neumotórax. Ateromatosis cálcica aórtica.
IMPRESIÓN DIAGNÓSTICA: Dudosa imagen sugerente de trombo embolismo pulmonar a nivel del origen del segmento apical del lóbulo superior derecho. Masa pulmonar basal derecha y nódulo pulmonar superior derecho, sin cambios significativos con respecto a control previo. Ha aumentado la densidad en vidrio esmerilado y patrón reticular de predominio periférico. Considerar toxicidad a drogas. Ateromatosis cálcica aorta.